TC de tórax
Descripción de hallazgos: Aorta torácica de calibre y trayecto conservados en todos los segmentos. Ateromatosis aórtica y de vasos supraaórticos parcialmente calcificada. Placa mixta con contenido hipodenso en el tercio proximal de la subclavia izquierda que determina estenosis moderada. No se identifican flaps de disección, hematomas intramurales o úlceras penetrantes. Como variante anatómica se identifica la emergencia, punta del tronco arterial braquiocefálico derecho y la AC común izquierda. Tronco de la arteria pulmonar de 25 milímetros de diámetro. Defectos de llene hipodensos, centrales, uno en la rama de la arteria para el segmento superior y otro en ramas subsegmentarias basales lateral y anterior del lóbulo inferior derecho así como en ramas subsegmentarias para segmentos basales del lóbulo inferior izquierdo. Relación VD/VI mayor a 1. Corazón de tamaño normal. Ateromatosis coronaria y calcificación en válvula aórtica. Pericardio sin alteraciones. Linfonodos mediastínicos de tamaño normal. Árbol traqueobronquial principal permeable. Enfisema paraseptal de leve bilateral de predominio apical. Atelectasias pasivas basales bilaterales, mayor a derecha. Derrame pleural laminar a derecha. Dos nódulos calcificados en el segmento basal lateral izquierdo, el mayor de 6 mm. Destrucción de las plataformas vertebrales T5 y T6 con procesos inflamatorios adyacentes en las partes blandas, con calcificaciones y una colección hidroaérea a derecha. Fractura aspecto no reciente en la 11° costilla izquierda.
Impresión diagnóstica: Tromboembolismo pulmonar bilateral con signos de sobrecarga derecha. Signos de espondilodiscitis T5-T6. Absceso paravertebral. Ateromatosis aórtica, coronaria y de vasos supraaórticos, con placa mixta en la arteria subclavia izquierda que determina estenosis moderada. Enfisema pulmonar leve.